DESCRIPCIÓN DE HALLAZGOS:
Árbol tráqueo-bronquial principal permeable. Grandes vasos mediastínicos de trayecto y calibre normal. Corazón de tamaño normal. Se observa enfisema centrolobulillar y más escaso paraseptal, de predominio en lóbulos superiores. Escaso vidrio esmerilado en porción posterior de segmento posterior derecho y ápico-posterior izquierdo en ambos segmentos superiores y más escasamente en lóbulo medio, língula y lóbulo inferior izquierdo. Mínimo derrame pleural bilateral. No se observa linfonodos mediastínicos aumentados de tamaño.

IMPRESIÓN:
Enfisema pulmonar. Focos de vidrio esmerilado bilateral sugerente de un compromiso inflamatorio-infeccioso.